Tomografía computada de tórax

Descripción de hallazgos:
Arbol tráqueo bronquial principal permeable. Pulmones adecuadamente insuflados, sin imágenes de condensación ni nódulos. Atelectasias subsegmentarias en el segmento basal posterior y segmentos superiores de ambos lóbulos inferiores. Superficies pleurales y pericardio sin alteraciones. Corazón de tamaño levemente aumentado. Se observan algunas placas calcificadas de arteria coronaria izquierda. Grandes vasos mediastínicos de trayecto y calibre normales. Se observa engrosamiento circunferencial de la pared de la aorta torácica, que se extiende al tronco braquiocefálico, arterias carótidas comunes y en forma más evidente al trayecto de las arterias subclavias, asociado aumento de la atenuación del tejido adiposo circundante adyacente. Se aprecia además extensión a su porción abdominal. No se visualizan áreas estenóticas ni dilataciones asociados. Arteria pulmonar sin cambios inflamatorios. El tronco de la arteria pulmonar mide 23 mm. Pequeña hernia diafragmática en relación al pilar izquierdo de contenido adiposo. Esqueleto torácico sin lesiones.

Impresión:
Hallazgos compatibles con arteritis de los grandes vasos. Examen sin evidencias de tromboembolismo pulmonar o disección aórtica.